TC DE TÓRAX

HALLAZGOS:
Árbol traqueo-bronquial principal permeable. Cambios fibrosos en la regiones superiores periféricos, mayor en los ápices, asociado a leve engrosamiento pleural postero-superior bilateral. No se observan imágenes de condensación ni nódulos mayores a 4mm. Enfisema centrolobulillar ya paraseptal de predominio en lóbulos superiores. Pericardio sin alteraciones. Corazón de tamaño normal. Grandes vasos mediastínicos de trayecto y calibre normales. Placas de ateroma en la pared aórtica. No se observan adenopatías mediastínicas Linfonodo hiliar derecho levemente aumentado de tamaño. Esqueleto torácico sin lesiones infiltrativas.

IMPRESIÓN:
Enfisema pulmonar. Leves cambios fibrosos apicales.